Hallazgos:
Aorta de adecuado calibre y trayecto al igual que sus ramas intra-torácicas, tronco braquio cefálico, arteria subclave izquierda y carótida izquierda, y abdominales, tronco celíaco, arteria mesentérica, arterias renales y arterias iliacas comunes y arterias intercostales y lumbares. No se observan extravasaciones del medio de contraste ni imágenes sugerentes de pseudo-aneurismas. Tronco de arteria pulmonar, mide 2.1 cm previo a su bifurcación, y al igual que sus ramas globales y segmentarias no se identifican defectos de llene sugerentes de trombo-embolismo. Corazón de adecuado tamaño. Mediastino sin alteraciones. Pequeñas bandas atelectásicas basales izquierdas.

Impresión:
Examen sin hallazgos de significado patológico.